TC de tórax

Descripción de hallazgos:
Vía aérea principal permeable. Pequeños traqueoceles en pared lateral derecha de la tráquea. Bronquiectasia varicosa en segmento basal posterior derecho. Pulmones adecuadamente insuflados, vidrio esmerilado periférico en todos los lóbulos pulmonares, de predominio en lóbulos inferiores. Atelectasias subsegmentarias bibasales. No se identifica derrame pleural ni neumotórax. Corazón de tamaño normal, sin derrame pericárdico. . Grandes vasos mediastínicos de trayecto y calibre normales. No se observan adenopatías mediastínicas. Esqueleto torácico sin lesiones de aspecto agresivo. Nódulo tiroideo derecho hipodenso con calcificaciones en su interior, de aproximadamente 12 mm. Diminución difusa de la atenuación del parénquima hepático, compatible con esteatosis.

Impresión:
Hallazgos altamente sugerentes de neumonía por COVID-19. Bronquiectasia del segmento basal posterior derecho. Nódulo tiroideo derecho, se sugiere estudio dirigido de forma diferida. Esteatosis hepática.